Tomografía computada de tórax

Descripción de hallazgos:
Árbol tráqueo-bronquial principal permeable. Leve engrosamiento difuso de las paredes bronquiales. No se observa imágenes de condensación ni nódulos sospechosos. Escasos nódulos centrolobulillares con disposición en “árbol en brote” en el segmento superior del lóbulo inferior derecho. Superficies pleurales sin alteraciones. No se observa derrame pleural. Grandes vasos mediastínicos de trayecto y calibre normal. Corazón de tamaño normal. Leve derrame pericárdico, con bolsillo posteroinferior de 13 mm. No se observa linfonodos mediastínicos ni hiliares aumentados de tamaño. No se observa lesiones óseas traumáticas ni destructivas del esqueleto torácico. Nódulos de Schmörl en columna dorsal media e inferior. Catéter venoso central derecho, con extremo distal en la unión cavo atrial.

Impresión:
Signos de bronquiolitis infecciosa leve en lóbulo inferior derecho. Leve derrame pericárdico.